Tomografía computada de tórax
Descripción de hallazgos: Árbol traqueo-bronquial principal permeable. No se observa focos de condensación ni nódulo de carácter sospechoso. Nódulos calcificados en el segmento basal lateral del lóbulo inferior derecho, benignos. Mínimo enfisema centrolobulillar en el lóbulo inferior izquierdo. Tenues imágenes micronodulares en vidrio esmerilado los lóbulos superiores, con aspecto de bronquiolitis en relación con hábito tabáquico. Superficies pleurales y pericardio sin alteraciones. Corazón de tamaño normal. Grandes vasos mediastínicos de calibre y trayecto normales, con placas de ateroma calcificadas en el arco aórtico y en las arterias coronarias. No se observa linfonodos mediastínicos aumentado de tamaño. Esqueleto torácico sin lesiones traumáticas ni infiltrativas evidentes.
Impresión: Examen sin evidencias de diseminación torácica de primario conocido. Mínimo enfisema pulmonar. Ateromatosis aorto-coronaria.